Tomografía computada de tórax
Hallazgos: Examen técnicamente adecuado, con buena opacificación de la arteria pulmonar y sus ramas. No se observan defectos de llene en el árbol arterial pulmonar compatibles con trombos. Tronco de la arteria pulmonar de 26 mm de diámetro. Cámaras cardiacas de tamaño conservado, con relación VD/VI < 1. Grandes vasos mediastínicos sin alteraciones. Algunas placas ateromatosas en el cayado aórtico. No se observan linfonodos mediastínicos aumentados de tamaño. No se observa derrame pleural ni pericárdico. Árbol traqueo-bronquial principal permeable. Pulmones adecuadamente insuflados, sin imágenes de condensación. Lesiones pulmonares bilaterales, en ambas bases, en língula y la de mayor tamaño en lóbulo medio que alcanza hasta 23 mm de diámetro mayor (imagen 141/326), de aspecto serpiginoso y que en la fase angiográfica presentan la misma atenuación que los vasos circundantes. Cambios degenerativos de la columna dorsal. Lesiones hepáticas de aspecto quístico y otras lesiones hipervasculares pequeñas similares a las descritas en el pulmon.
Impresión: Examen sin evidencias de tromboembolismo pulmonar. Malformaciones arteriovenosas pulmonares bilaterales y telangiectasias hepáticas, que pueden estar en contexto de Enfermedad de Rendu-Osler-Weber. Lesiones hepáticas de aspecto quístico. Ateromatosis aórtica.